Tomografía computada de tórax

Descripción de hallazgos:
Tráquea y bronquios principales permeables. Linfonodos peritraqueales menores de 10 mm. Corazón de tamaño normal sin derrame pericárdico. Clips metálicos en el mediastino y presencia de una colección laminar retroesternal de aproximadamente 8 x 1.5 cm. Los campos pulmonares se observan moderadamente expandidos con fenómenos hipoventilatorios en las bases sin imágenes de condensación ni nódulos. Derrame pleural izquierdo de moderada cuantía. Elementos de sutura en relación a esternotomía.